TC de tórax

Hallazgos:
Tubo endotraqueal en posición adecuada. Sonda enteral avanzada hasta abdomen. Línea venosa en vena cava superior. Drenaje pleural derecho con su extremo distal en el tercio superior y anterior. Importante disminución del derrame pleural derecho en comparación con examen previo. Derrame pleural izquierdo de moderada cuantía, discretamente mayor en relación a control previo. La imagen de hematoma mediastínico para cardíaco derecho ha disminuido a la mitad de su volumen aproximadamente. Opacidades de relleno alveolar difusas bilaterales, asociadas a áreas de atenuación en vidrio esmerilado y dilatación y distorsión de estructuras bronquiales lo que sugiere algún grado de organización (etapa fibroproliferativa de su SDRA). En el pulmón izquierdo han aparecido zonas de relleno alveolar en el lóbulo superior e inferior, donde existía solo atenuación en vidrio esmerilado en control previo. Esto puede corresponder a focos de neumonia sobreagreados. El pulmón derecho no es comparable (en control previo estaba completamente colapsado por el derrame pleural). El árbol bronquial principal se observa permeable. Prótesis valvular mitral y de anuloplastía tricuspídea.